Tomografía computada de tórax
Antecedentes clínicos: Síndrome consuntivo. Desfuncionalización. Tos hemoptoica.
Hallazgos: Tráquea y bronquios permeables. Disminución de calibre y bronquios segmentarios superiores derechos. Atelectasia parcial del lóbulo superior derecho y completa del lóbulo medio. Extensa condensación en el lóbulo superior derecho con vidrio esmerilado asociado y, con densidad aumentada en un área de la periferia del lóbulo superior derecho que impresiona corresponder a extravasación de medio de contraste. Los vasos arteriales para el lóbulo superior y en el lóbulo medio se observan disminuidos de calibre y parcialmente definidos en la región proximal. Las estructuras broncovasculares en la región central del pulmón derecho se observan engrosadas , lo que es particularmente evidente en la pared posterior del bronquio intermediario, lo que se asocia adenopatías adyacentes, de hasta 12 mm en el eje menor. También se observan adenopatías mediastínicas, la mayor de ellas paraaórtica de 12 mm. Derrame pleural tabicado derecho adyacente a la condensación y atelectasia previamente descrita y derrame pleural libre en la región basal posterior derecha, moderado. En el pulmón izquierdo no se observan imágenes de condensación, pequeños nódulos apicales superiores izquierdos, el mayor de ellos de 5 mm (imagen 50). No se observa derrame pleural izquierdo. Aorta torácica y arteria pulmonar de calibre conservado. Corazón de tamaño normal. Adenopatías cervicales inferiores bilaterales, de hasta 10 mm. Adenopatía axilar izquierda de 10 mm. Numerosas lesiones óseas de predominio esclerótico, más evidentes en los cuerpos vertebrales.
Impresión: Extensa condensación y atelectasia del lóbulo superior derecho y lóbulo medio de aspecto neoplásico con signos de sangrado reciente. Signos de infiltración neoplásica hiliar derecha, adenopatías hiliares y mediastínicas. Adenopatías cervicales inferiores y axilar izquierda. Metástasis óseas.